Informe de TC de tórax
Hallazgos: AORTA TORACICA Válvula aortica de morfología tricúspide, con rafe incompleto entre las valvas del seno derecho y no coronariano. Engrosamiento y severa esclerosis cálcica de los velos principalmente en las cúspides valvulares, movimiento severamente disminuido de los velos. Aorta ascendente de calibre normal . Arco aórtico de calibre normal con calcificación leve. Mediciones de raíz aortica Anillo valvular aórtico Diámetro máx. de anillo 30 mm Diámetro min. de anillo 24,5 mm Área de anillo 5,74 cm 2 Perímetro: 8,77 cm Raíz aortica y aorta ascendente Senos de Valsalva 38 mm Diámetro unión sino-tubular 30,8 mm Diámetro máximo aorta ascendente 39,2 mm Tronco coronario izquierdo-anillo: 14,6 mm Tronco coronario derecho-anillo 16,1 mm ANGULO MEJOR PROYECCION DE TRABAJO Oblicua anterior derecha 11 ° ; caudal 19° ILIACAS DERECHO IZQUIERDO Diam min Calcio Tortuosidad Diam min Calcio Tortuosidad Iliaca común 11.8 mm leve moderada 12.2 leve muy severa Iliaca externa 7.3 mm leve Leve 7.3 mm leve Leve Femoral común 8.5 mm NO leve 8.7 mm leve Leve AORTA ABDOMINAL: Aorta abdominal sin estenosis, con leve ateromatosis calcificada. Presenta tortuosidad moderada con curvatura en S itálica, y una mínima dilatación fusiforme del segmento infrarrenal. Origen del tronco celiaco, mesentérica superior e inferior de trayectos y calibres conservados derecha. La arteria renal derecha presenta pequeña placa ateroma calcificada marginal. La irrigación del riñón izquierdo de estado por dos arterias renales como variante anatómica, ambas permeables sin placas. Otros hallazgos: Opacidades reticulares y bronquiolectasias por tracción pulmonares bilaterales, de predominio periférico, sin claro gradiente craneocaudal, con engrosamiento septal, sin panalización, asociado a aumento de la densidad en vidrio esmerilado parcheada, respecto a la tomografía precedente (02/01/2018) han disminuido significativamente la opacidades de relleno alveolar, engrosamiento del intersticio axial, y de las cisuras. Severa hipertrofia concéntrica del VI. Arterias coronarias de origen convencional, dominancia CD, no se observan placas ateromatosas ni áreas de estenosis en los trayectos proximales.
Impresión: Leve ateromatosis cálcica aortoilíaca. Tortuosidad muy severa del segmento ilíaco común izquierdo, tortuosidad moderada de la aorta abdominal. Enfermedad pulmonar difusa con elementos de fibrosis, de limitada extensión. Significativa disminución de los signos de congestión pulmonar. Hipertrofia concéntrica severa del VI. Dr. [NOMBRE] DR C